TC de tórax

Hallazgos:
Árbol tráqueo-bronquial principal permeable. Grandes vasos mediastínicos de trayecto y calibre normal. Pulmones bien insuflados, sin imágenes de condensación Numerosos nódulos pulmonares bilaterales, la mayoría de ellos cavitados, de distribución al azar, la de mayor tamaño de 10 mm en es segmento apicoposterior del LSI. No se observa derrame pleural. No se observa linfonodos mediastínicos aumentados de tamaño. Corazón de tamaño normal. Pequeñas hernias diafragmaticas posteriores conteniendo tejido adiposo bilateral. Cambios degenerativos de la columna dorsal.

Impresión diagnóstica:
Nódulos pulmonares bilaterales, la mayoría cavitados probablemente implantes secundarios.